Hallazgos: Vía aérea principal permeable. No se observa focos de condensación ni derrame pleural. Múltiples nódulos calcificados, predominantemente en segmentos basales del LID y adyacentes a la pleura diafragmática ipsilateral. Corazón de tamaño normal. No se observa derrame pericárdico. Ateromatosis coronaria. Grandes vasos mediastínicos de trayecto y tamaño normal. Aorta abdominal con calcificaciones parietales. Linfonodos mediastínicos de tamaño normal, algunos de ellos calcificados. Esqueleto torácico sin lesiones traumáticas ni destructivas. Litiasis renal derecha como hallazgo incidental.
Impresión: Numerosas calcificaciones parenquimatosas basales bilaterales mayores a derecha, compatibles con osificación pulmonar dendriforme. Ateromatosis aórtica y coronaria.